Informe de TC de tórax

Descripción de hallazgos:
Árbol traqueo-bronquial principal permeable. Múltiples focos de condensación y opacidades en vidrio esmerilado, de distribución periférica y algunos de morfología redondeada que comprometen todos los lóbulos pulmonares Superficies pleurales y pericardio sin alteraciones. Corazón de tamaño normal. Grandes vasos mediastínicos de trayecto de calibre normal. No se observan linfonodos mayores de 10 mm. No se observan lesiones óseas de aspecto agresivo. En los segmentos visibles del abdomen se observa hígado de densidad disminuida y bazo aumentado de tamaño de hasta 15 cm.

Impresión:
Neumonía multifocal con patrón sugerente de COVID. Esteatosis hepática. Esplenomegalia.